Hallazgos:
Traquea y bronquios principales permeables. En el parénquima pulmonar se observa una bula apical derecha de 2 cm. de diámetro. No se observan nódulos ni masas pulmonares. Superficies pleurales normales. Grandes vasos de configuración y calibre normal. El ventrículo izquierdo es prominente. No se observa derrame pericárdico.